INFORME DE TC DE TÓRAX
HALLAZGOS: Árbol traqueo-bronquial principal permeable. No se observan imágenes de condensación ni nódulos. Atelectasia subsegmentaria asociado a bronquiectasias cilíndricas y varicosas en el segmento medial del lóbulo medio. Superficies pleurales y pericardio sin alteraciones. Corazón de tamaño normal. Grandes vasos mediastínicos de trayecto y calibre normales. No se observan linfonodos mediastínicos aumentados de tamaño. Esqueleto torácico sin lesiones traumáticas ni infiltrativas evidentes.
IMPRESIÓN DIAGNÓSTICA: Atelectasia subsegmentaria asociado a bronquiectasias cilíndricas y varicosas en el segmento medial del lóbulo medio, de aspecto residual.